Informe de TC de tórax
Hallazgos: Traquea y bronquios principales permeables, estenosis del bronquio para el segmento lateral del lóbulo medio, estenosis de los bronquios para los segmentos posteriores del lóbulo posterior y anterior derechos. Aorta alongada, de calibre normal. Calcificaciones parietales. Tronco de la arteria pulmonar de 33 mm. Pulmones bien insuflado. Condensación atelectásica y bronquiectasias del lóbulo inferior derecho Numerosos nódulos sólidos pulmonares bilaterales distribuidos al azar, el mayor d ellos de 6 mm en el segmento lateral del lóbulo medio. Derrame pleural laminar derecho. Adenopatías mediastínicas pretraqueales, subcarinales, cervicales, hiliares de hasta 24 mm con centro hipodenso. Corazón aumentado de tamaño Cambios degenerativos de la columna dorsal.
Impresión: Múltiples nódulos pulmonares, con aspecto de implantes secundarios. Adenopatías mediastínicas y cervicales que impresionan corresponder a compromiso secundario neoplásico. Signos de hipertensión pulmonar. Estenosis bronquiales segmentarias y subsegmentarias a derecha. Bronquiectasias y foco de condensación atelectásico basal izquierdo. Ateromatosis aortica. Cadiomegalia.